Tomografía computada de tórax

Descripción de hallazgos:
Tráquea y bronquios principales permeables. Engrosamiento bronquial bilateral de predominio en lóbulos inferiores. Impactación mucosa en vía aérea periférica. Bronquiectasias cilíndricas en los lóbulos inferiores. Foco de condensación heterogéneo, con áreas de vidrio esmerilado y engrosamiento septal en el segmento medial del lóbulo medio. Condensación peribronquial en el segmento superior del lóbulo inferior derecho, que determina dilatación bronquial focal. Imágenes focales en vidrio esmerilado en lóbulos superiores. Nódulo pulmonar sólido con calcificación central en el segmento anterior de lóbulo superior izquierdo, mide 10 mm (imagen 96) y nódulos subpleurales algunos calcificados, de hasta 8 mm en el lóbulo superior izquierdo (imagen 49), benignos. Leve derrame pleural a derecha. Corazón de tamaño normal. Mínimo engrosamiento pericárdico. Calcificaciones coronarias. El tronco de la arteria pulmonar está levemente aumentado de calibre, mide 31 mm. No se observa linfonodos mediastínicos e hiliares mayores 10 mm. No se identifica lesiones óseas de aspecto agresivo. Disminución de altura e irregularidad de cuerpos vertebrales dorsales medios y bajo, de aspecto degenerativo.

Impresión:
Focos de condensación del lóbulo medio y lóbulo inferior derecho y áreas de vidrio esmerilado en lóbulos superiores derecho, de aspecto inflamatorio-infeccioso. Bronquiectasias bibasales y signos inflamatorios bronquiales. Leve derrame pleural a derecha. Ateromatosis coronaria.